TC de tórax

Hallazgos:
Árbol tráqueo-bronquial principal permeable. Grandes vasos mediastínicos de trayecto y calibre normal. Opacidades en vidrio esmerilado y engrosamiento del intersticio intralobulillar de distribución peribroncovascular y periférico, asociado a bronquioloectasias por tracción en ambos pulmones. El compromiso es predominante en los lobulos superiores. Mínimos engrosamientos de la pleura parietal con tenues calcificaciones bilaterales. Corchetes metalicos en el lobulo superior derecho (antecedente de biopsia quirúrgica). Imagen aérea quística de 14 mm en segmento superior del LID. No se observa derrame pleural. Adenopatía subcarinal. Corazón de tamaño normal. Placas calcicas en arco aortico.

Impresión diagnóstica:
Los hallazgos descritos son compatibles con neumonitis por hipersensibilidad crónica. Engrosamiento pleural de aspecto inespecifico.